Tomografía computada de tórax

Descripción de hallazgos:
Árbol tráqueo-bronquial principal permeable. Nódulo pulmonar de 2 mm en el segmento posterior del LSD (imagen 162), 4 nódulos de hasta 4 mm en el LII y otro en língula (imágenes 205, 211, 213, 219, 220). Pleura sin alteraciones. Corazón de tamaño normal. Pericardio sin alteraciones. Grandes vasos mediastínicos de trayecto y calibre normal. Calcificaciones de arterias coronarias. No se observa linfonodos mediastínicos aumentados de tamaño. Esqueleto sin lesiones infiltrativas. Costilla cervical derecha fusionada con primer y segundo arcos costales derechos.

Impresión diagnóstica:
Pequeños nódulos pulmonares bilaterales de naturaleza indeterminada.